Tomografía computada de tórax
Descripción de hallazgos: Tráquea y bronquios de calibre normal, permeables. Persiste nódulo de 4 mm en segmento antero-medial del lóbulo inferior izquierdo que no ha variado de tamaño respecto del control tomográfico previo. Nódulo de 2 mm anterior del lóbulo superior derecho, sin cambios. Nódulo calcificado de 2 mm en segmento superior del lóbulo inferior izquierdo sin cambios. No se han agregado nuevas lesiones nodulares pulmonares ni áreas de condensación. Superficies pleurales lisas. Corazón de tamaño normal. Arteria pulmonar de calibre conservado. Aorta de calibre y trayecto normales. No se han agregado adenopatías mediastínicas ni axilares. Prótesis humeral izquierda. No se han agregado lesiones óseas destructivas.
Impresión: Pequeños nódulos pulmonares bilaterales, estables.